TC DE TÓRAX
DESCRIPCIÓN DE HALLAZGOS: Se comparan todas las lesiones nodulares mayores de 10 mm de diámetro, no observándose variaciones con respecto a control previo. No han aparecido nuevas lesiones. La lesión cavitada del lóbulo superior derecho, se ha transformado en una banda densa de aspecto cicatricial. Acentuado enfisema, sin variaciones. Hipertrofia de las arterias bronquiales. No se observa derrame pleural. No se observa nódulos en las glándulas suprarrenales. Porción visible del hígado de estructura homogénea, sin lesiones focales.